TOMOGRAFÍA COMPUTADA DE TÓRAX

HALLAZGOS:
Arbol traqueobronquial principal permeable. La imagen residual del lóbulo superior izquierdo con retracción y dilatación bronquial persiste sin cambios. Como variante anatómica, la arteria subclavia derecha tiene un origen aberrante con curso retro-esofágico. Resto de grandes vasos mediastínicos de calibre y trayecto normales. Nódulo en vidrio esmerilado de 5 mm en el lóbulo medio (imagen 66), sin cambios. No se observan nódulos sospechosos. No se identifican adenopatías mediastínicas. No se observa derrame pleural. Corazón de tamaño normal. Leve derrame pericárdico, sin cambios. Ascenso del hemidiafragma izquierdo Reservorio de quimioterapia en el espacio subcutáneo pectoral izquierdo, con en el extremo distal del catéter en vena cava superior. No se identifican lesiones oseas toráxicas destructivas.

IMPRESIÓN DIAGNÓSTICA:
Control CA pulmonar izquierdo. Lesión residual sin cambios. Pequeños nódulos pulmonares estables. Leve derrame pericárdico, de similar cuantía.